DESCRIPCIÓN DE HALLAZGOS: Examen con adecuada opacificación de la arteria pulmonar y sus ramas, sin identificarse defectos de llene compatibles con trombos. Tronco de la arteria pulmonar de 17 mm de diámetro. Corazón de tamaño normal, con relación VD/VI cercana a 1. Pericardio fino. Aorta y vasos supraaórticos permeables y de calibre normal. Superficies pleurales sin alteraciones. Adenopatías subcarinal de 12 mm e hiliares derechas de hasta 10 mm. Vía aérea principal permeable. Focos de condensación y de vidrio esmerilado que comprometen todos los lóbulos derechos, y en el segmento superior del LII y língula, de distribución periférica y peribroncovascular, la mayoría de morfología redondeada, con mayor compromiso del lóbulo inferior. No se observan nódulos sospechosos. Esqueleto torácico sin lesiones traumáticas ni de aspecto agresivo. Hígado de forma y tamaño normales, con disminución difusa de su densidad.
IMPRESIÓN DIAGNÓSTICA: Sin evidencia de tromboembolismo pulmonar. Neumonía multifocal de predominio derecho, con patrón altamente sugerente de COVID-19. Adenopatías subcarinal e hiliar derechas, de aspecto reactivo. Esteatosis hepática.